Informe de TC de tórax

Hallazgos:
Examen técnicamente adecuado con suficiente contraste a nivel del tronco de la arteria pulmonar y sus principales ramas. No se observan defectos de llene compatibles con trombos en la arteria pulmonar ni en sus principales ramas. Corazón de tamaño normal. Relación VD/VI menor a 1. Grandes vasos mediastínicos de calibre y trayecto conservados. No se observan linfonodos mediastínicos mayores de 10 mm de diámetro menor. Superficies pleurales y pericárdicas sin alteraciones. Árbol traqueo-bronquial principal permeable. Pulmones hipoinsuflados, con una pequeña área de atrapamiento adherido basal derecha, inespecífica. No se observan nódulos sospechosos. Esqueleto torácico sin lesiones traumáticas ni destructivas evidentes.

Impresión:
Examen sin evidencia de tromboembolismo pulmonar.